HALLAZGOS: Tráquea y bronquios principales permeables. Condensación y atelectasia de ambos lóbulos inferiores, asociado a extenso derrame pleural bilateral mayor a derecha. Opacidades focales en vidrio esmerilado en el segmento anterior del lóbulo superior izquierdo de aspecto inespecifico Nódulo solido de 15 mm de diámetro en el segmento apical del lóbulo superior derecho. Enfisema centro lobulillar bilateral de predominio en ambos lóbulos superiores. Leve aumento de calibre del tronco de la arteria pulmonar, de 33 mm de diámetro. Resto de los grandes vasos mediastínicos de calibre y trayecto conservado. La aorta ascendente mide 37.5 mm. y la aorta descendente 32 mm., de diámetro mayor respectivamente. Ateromatosis cálcica aórtica leve. Corazón de tamaño normal. Mínimo derrame pericárdico. Ateromatosis cálcica coronaria. No se observa neumotórax. No se observan linfonodos hiliares ni mediastínicos aumentados de tamaño. Fracturas costales bilaterales no consolidadas.
IMPRESIÓN: Atelectasia y condensacion de ambos lóbulos inferiores asociado a derrame pleural bilateral, según lo descrito. Imagenes focales en vidrio esmerilado en el lóbulo superior izquierdo, que pueden ser de origen inflamatorio-infeccioso. Nódulo pulmonar solido del LSD de naturaleza indeterminada Enfisema pulmonar Leve aumento de calibre del tronco de la arteria pulmonar, que puede traducir hipertensión pulmonar.